Informe de TC de tórax

Descripción de hallazgos:
Árbol traqueo -bronquial principal permeable. No se observa focos de condensación. Persiste ascenso del hemidiafragma derecho, con atelectasia de gran parte del lóbulo medio y lóbulo inferior derecho de similar cuantía. Bandas atelectásicas basales izquierdas. Pequeñas opacidades nodulares de 4 mm adosados a la cisura izquierda y uno poligonal en segmento basal posterior del lóbulo inferior izquierdo, con las características de linfonodos intrapulmonares, sin cambios. No han aparecido nódulos pulmonares de aspecto sospechoso. No se observa derrame pleural. Grandes vasos mediastínicos de calibre conservado. Calcificaciones parietales aórticas y en troncos supraaórticos. Corazón de tamaño normal con calcificaciones coronarias, en el plano valvular aórtico y en el anillo mitral. No se observa derrame pericárdico. Linfonodo prevascular derecho de 13 mm sin cambios significativos de tamaño. Linfonodos retrocrurales y periesofágicos de hasta 6mm tampoco muestran variación significativa de tamaño. Reservorio de quimioterapia pectoral izquierdo, con extremo distal del catéter insinuado en vena cava superior. No se observa lesiones óseas destructivas en el esqueleto torácico. Resto sin cambios.

Impresión:
Pequeña adenopatía prevascular derecha inespecífica, sin cambios significativos. Atelectasias del lóbulo medio e inferior derecho. Ateromatosis aortocoronaria.